Informe de TC de tórax
Hallazgos: Se logra adecuado contraste a nivel de la arteria pulmonar. Se observa defecto de llene periférico en arteria pulmonar interlobar izquierda, con finas defectos lineales extendiéndose hacia las arterias segmentarias distales. En arterias segmentarias del lóbulo superior derecho se observa también algunos defectos lineales. Calibre de la arteria pulmonar a nivel de la bifurcación de 29 mm. Se observa desviación del tabique interventricular, con relación VD/VI mayor a uno, sugerente de sobrecarga del ventrículo derecho. Aorta ascendente de 36 mm, se visualiza en aorta descendente defecto periférico de borde interno liso y bien definido que va desde el nivel de la bifurcación de la arteria pulmonar hasta porciones visibles de la aorta abdominal, donde alcanza un calibre de 36 mm. (estos hallazgos ya estaban descritos en tomografía computada de abdomen del año 2006. Arbol traqueobronquial principal permeable. No se observan linfonodos mediastínicos ni hiliares aumentados de tamaño. En el parénquima pulmonar se observan algunos nódulos centrolobulillares en vidrio esmerilado, Algunas zonas de patrón en mosaico asociado a dilatación de arterias bronquiales Atelectasias bibasales planas. No se observa derrame pleural ni neumotórax.
Impresión diagnóstica: Tromboembolismo pulmonar con signos sugerentes de sobrecarga del ventrículo derecho. Por las caracteristicas de los trombos y los hallazgos asociados (mosaico, dilatación de arterias bronquiales), posiblemente se trata de un tromboembolismo pulmonar cronico La imagen de aorta descendente impresiona corresponder a falso lumen trombosado de disección antigua. Por su borde medial bien definido parace menos probable un trombo intraluminal.